Tomografía computada de tórax

Hallazgos:
Se observaron nódulos en los siguientes segmentos: · Posterior del lóbulo inferior derecho: 3 mm. · Posterior del lóbulo inferior izquierdo: 4 mm. · Posterior del lóbulo superior derecho: 5 mm. · Lateral del lóbulo inferior izquierdo: 2 mm. No se observan focos de condensación. Superficies pleurales normales. Grandes vasos de calibre normal. Nacimiento en la región medial del cayado aórtico de la arteria subclavia derecha que pasa por detrás del esófago. Corazón de tamaño normal. Linfonodos mediastínicos sin alteraciones.

Impresión:
Pequeños nódulos pulmonares, de naturaleza indeterminada. Arteria subclavia derecha aberrante como variante.